TC de tórax

Hallazgos:
Árbol traqueo- bronquial principal permeable. Pulmones sin imágenes de condensación. Pequeño nódulo de 2 mm en segmento anterior del lóbulo superior izquierdo (imagen 83). Leve retículo periférico asociado a mínimas bronquiolectasias por tracción en ambas bases. No se observa panal. Superficies pleurales y pericardio sin alteraciones. Corazón de tamaño normal. Tronco de la arteria pulmonar de calibre aumentado, mide 32 mm. Resto de grandes vasos mediastínicos de trayecto y calibre normal. Ateromatosis cálcica de la raíz aórtica, arco aórtico y vasos supraaórticos. No se observan linfonodos mediastínicos aumentados de tamaño. Esqueleto torácico sin lesiones traumáticas ni destructivas.

Impresión:
Pequeño nódulo pulmonar izquierdo de naturaleza indeterminada. Signos de enfermedad pulmonar intersticial leve, con mínimos elementos de fibrosis. Dilatación del tronco la arteria pulmonar. Ateromatosis cálcica aórtica y de vasos supraaórticos.